Hallazgos: Árbol traqueobronquial principal permeable. En este control no se identifican deformidades traqueales o herniaciones del cuff. Moderada cantidad de secreciones traqueales, en bronquios principales y lobares derechos, con oclusión del bronquio intermedio y sus ramas para el lóbulo inferior. Tubo traqueal con extremo distal a 11 mm de la carina. Cuff distendido hasta 27 mm. Significativa menor extensión y densidad global de las condensaciones multifocales, con desarrollo de atelectasia - condensación completa del LID. Derrame pleural mínimo bilateral, de similar cuantía. El tronco de la arteria pulmonar mide 30 mm. Leve ateromatosis parcialmente calcificada de aorta y vasos supraorticos. Catéteres centrales periféricos bilaterales con extremos en vena cava superior. Resolución completa del neumomediastino. Corazón con dilatación auricular izquierda, sin derrame pericárdico. Lindonodos mediastínicos de tamaño normal. Sin lesiones óseas de aspecto agresivo. Sonda enteral con extremo distal en cuerpo gástrico.
Impresión: Control de lesión traqueobronquial con resolución completa del neumomediastino. Condensación-atelectasia completa del LID, con oclusión bronquial por tapones mucosos. Disminución del compromiso pulmonar multifocal. Resto sin cambios.